INFORME DE TC DE TÓRAX
HALLAZGOS: Se logra adecuado contraste a nivel de arteria pulmonar y ramas segmentarias. No se observan defectos de llene sugerentes de trombos. Arteria pulmonar a nivel de la bifurcación de calibre normal. Cámaras cardiacas de tamaño normal, sin desviación de septo y con relación VD/VI menor a 1. Tráquea y bronquios fuentes permeables. El bronquio lobar inferior izquierdo se encuentra actualmente permeable. Han aparecido opacidades en vidrio esmerilado hacia el lóbulo superior derecho. Ha disminuido el foco de condensación del lóbulo inferior izquierdo, asociado a atelectasia. Disminución significativa del área en vidrio esmerilado y relleno alveolar en el segmento apicoposterior de lóbulo superior izquierdo. Se han agregado focos de relleno alveolar junto con atelectasias en los segmentos basales posterior y lateral del lóbulo inferior derecho. No hay variaciones en el foco de relleno alveolar periférico en el segmento posterior del lóbulo superior derecho asociado a nódulos centrolobulillares en dicho lóbulo. Derrame pleural laminar bilateral, sin cambios. Resto del estudio sin cambios.
IMPRESIÓN DIAGNÓSTICA: Examen negativo para tromboembolismo pulmonar. Aparición de focos en vidrio esmerilado en el lóbulo superior derecho y relleno alveolar- atelectasia en lóbulo inferior ipsilateral. Disminución compromiso alveolar de los lóbulos superior e inferior izquierdo, sin signos de obstrucción bronquial en el lóbulo inferior izquierdo. Derrame pleural laminar bilateral, sin cambios.